Tomografía computada de tórax

Hallazgos:
Árbol tráqueo bronquial principal permeable. Aorta y arteria pulmonar de trayecto y calibre normales. No se observa linfonodos mediastínicos aumentados de tamaño. Pequeños nódulos pulmonares calcificados de aspecto residual bilaterales. Nódulo sólido de 5 mm de diámetro en el segmento basal lateral del lóbulo inferior derecho. Cámara cardiaca de tamaño normal. En arco anterior de la sexta costilla izquierda, se observa fractura con callo óseo en formación. No se observa neumotórax ni derrame pleural.